Hallazgos: Examen técnicamente adecuado, con buena opacificación de la arteria pulmonar y sus ramas. Se observan múltiples defectos de llene en el árbol arterial pulmonar compatibles con trombos, localizados en el segmento distal arteria pulmonar derecha con extensión hacia las arterias lobar superior y del bronquio intermedio. A izquierda se observan defectos de llene en las arterias segmentarias de los lóbulos apicoposterior, lingular y basales anteromedial y posterior. Tronco de la arteria pulmonar de 26 mm de diámetro. Cámaras cardiacas de tamaño conservado, con relación VD/VI < 1. Grandes vasos mediastínicos sin alteraciones. Placas calcificadas en arco aórtico. No se observan linfonodos mediastínicos aumentados de tamaño. Superficies pleurales y pericardio sin alteraciones. Árbol traqueo-bronquial principal permeable. Pulmones adecuadamente insuflados, con múltiples nódulos pulmonares bilaterales de distribución azarosa sugerentes de implantes secundarios. Esqueleto torácico sin lesiones traumáticas ni infiltrativas evidentes. En cortes de abdomen se identifica una lesión hipodensa en cabeza y cuerpo del páncreas de aspecto neoplásico asociado a múltiples lesiones focales hipodensas hepáticas sugerentes de implantes secundarios. Además se observa una lesión hipodensa renal izquierda y liquido libre periesplénico.
Impresión: Hallazgos compatibles con tromboembolismo pulmonar de aspecto reciente de la rama derecha de la arteria pulmonar con extensión hacia los segmentos descritos y de ramas segmentarias izquierdas de los lóbulos apicoposterior, lingular y basales anteromedial y posterior, sin signos de sobrecarga de las cavidades derechas.. Múltiples nódulos pulmonares bilaterales sugerentes de implantes secundarios. Lesión en cabeza y cuerpo del páncreas de aspecto neoplásico asociado a lesiones focales hepáticas sugerentes de implantes secundarios.